Tomografía computada de tórax
Descripción de hallazgos: Examen técnicamente adecuado, con buena opacificación de la arteria pulmonar y sus ramas. No se observan defectos de llene en el árbol arterial pulmonar compatibles con trombos. Tronco de la arteria pulmonar de 22 mm de diámetro. Cámaras cardiacas de tamaño conservado, con relación VD/VI < 1. Grandes vasos mediastínicos sin alteraciones. No se observan linfonodos mediastínicos aumentados de tamaño. Superficies pleurales y pericardio sin alteraciones. Tráquea y bronquios fuentes permeables. Atelectasia completa del lóbulo superior derecho, con amputación del bronquio para este lóbulo. No se observan imágenes de condensación ni nódulos sospechosos en el resto del campo pulmonar. Escaso retículo intralobulillar en el aspecto declive de la base pulmonar izquierda. Pudiera corresponder a fenómenos de hipoinsuflación. Esqueleto torácico sin lesiones traumáticas ni infiltrativas evidentes.
Impresión: Examen sin evidencia e tromboembolismo pulmonar actual. Atelectasia del lóbulo superior derecho.